TC de tórax

Hallazgos:
Examen técnicamente adecuado, con buena opacificación de la arteria pulmonar y sus ramas. No se observan defectos de llene en el árbol arterial pulmonar compatibles con trombos. Tronco de la arteria pulmonar de 28 mm de diámetro, de leve mayor calibre respecto a estudio previo. Cámaras cardiacas de tamaño conservado, con relación VD/VI < 1. Calcificaciones en vasos coronarios. Grandes vasos mediastínicos sin alteraciones. Ateromatosis aórtica. Pericardio sin alteraciones. Foco de condensación-atelectasia basal inferior derecho de aproximadamente 94 x 74 mm, que podría corresponder a aumento de tamaño de la masa pulmonar perihiliar, que determina disminución del lumen bronquial y de las estructuras vasculares y se extiende comprometiendo el mediastino de la región subcarinal, asociada a foco inflamatorio-infeccioso y/o atelectásico. Aumento de tamaño y número de los múltiples nódulos y masas pulmonares sólidas, la del lóbulo superior izquierdo mide actualmente 75 x 44 mm. Aéreas de vidrio esmerilado con distribución en mosaico. Mayor engrosamiento septal nodular e irregular de predominio en lóbulos inferiores. Derrame pleural bilateral leve, mayor a derecha. Aumento de tamaño de las adenopatías mediastínicas e hiliares izquierdas. Aumento de tamaño de la masa de la glándula mamaria izquierda, mide 78 x 45 x 55 mm de diámetro en sus ejes transverso, anteroposterior y longitudinal respectivamente. Adenopatías axilares de similar tamaño respecto a estudio previo. Resto de árbol traqueo-bronquial permeable. Múltiples lesiones osteolíticas comprometiendo todos los cuerpos vertebrales dorsales y el 2°, 3°, 5°, 6°, 8°, 9° y 10° a izquierda y 2°, 5°, 6°, 8°, 9° y 10° Lesión nodular focal hepática de aproximadamente 28 mm no visible en estudio previo. Colecistolitiasis. IMPRESIÓN TOMOGRÁFICA: Exa

Impresión diagnóstica:
Foco de condensación-atelectasia basal inferior derecho, que podría corresponder a aumento de tamaño de la masa pulmonar perihiliar, asociada a foco inflamatorio-infeccioso. Leve derrame pleural bilateral, mayor a derecha. Aumento de tamaño de la neoplasia mamaria izquierda. Progresión de la enfermedad metastásica, caracterizada por aumento de número y tamaño de los nódulos y masas pulmonares, adenopatías mediastínicas e hiliares y compromiso del esqueleto torácico. Lesión focal hepática, no visible en estudio previo, de aspecto neoplásico secundario. Resto sin cambios significativos.